Tomografía computada de tórax

Hallazgos:
Árbol traqueo-bronquial principal permeable. Pulmones adecuadamente insuflados, sin imágenes de condensación. En el control actual se comprueba que las dos imágenes nodulares corresponden a impactación mucosa en la bifurcación de un bronquio subsegmentario. Nódulo cisural izquierdo de aspecto benigno, sin cambios. Superficies pleurales sin alteraciones. Corazón de tamaño normal. Pericardio sin alteraciones. Grandes vasos mediastínicos de trayecto y calibre normales. No se observan linfonodos mediastínicos aumentados de tamaño. Esqueleto torácico sin lesiones.

Impresión:
Nódulos en segmento basal lateral de LII que corresponden a impactación mucosa de vía aérea pequeña. Nódulos paracisural izquierdo sin cambios, con aspecto de linfonodo intrapulmonar.